HALLAZGOS: Tráquea y bronquios principales permeables. Secreciones en la tráquea y bronquios lobares y segmentarios izquierdos. Sin condensaciones pulmonares. Finas atelectasias subsegmentarias bibasales. Nódulo sólido de 7 mm en el segmento anterior del lóbulo superior izquierdo (Imagen 154), sin cambios. No han aparecido nuevos nódulos pulmonares. Pleura y pericardio sin alteraciones. Catéter venoso central con reservorio en hemitórax superior derecho y extremo distal de vena cava superior. Leve aumento de calibre de la aorta ascendente, sin cambios. Corazón de tamaño normal. Adenopatías mediastínicas e hiliares de hasta 12 mm, sin cambios significativos. No se observa nuevos linfonodos mayores a 10 mm. No se identifica lesiones óseas destructivas.
IMPRESIÓN DIAGNÓSTICA: Nódulo pulmonar izquierdo, dilatación de aorta ascendente y adenopatías mediastínicas e hiliares, sin cambios significativos.